Informe de TC de tórax

Hallazgos:
Examen con adecuada opacificación de la arteria pulmonar. No se observan defectos de llene en el tronco, ramas principales, segmentarias y subsegmentarias de la arteria pulmonar. El tronco pulmonar mide 32 mm. Corazón levemente aumentado de tamaño. Pericardio sin alteraciones. No hay dilatación del VD. Placas de ateroma calcificado en aorta torácica, ramas supra aórticas y arterias coronarias. Drenaje venoso anómalo del segmento anterior del lóbulo superior derecho, que drena directamente la vena cava superior, asociado a atrofia de la vena pulmonar superior derecha, que solo drena el segmento posterior. Se identifica hipertrofia de arterias bronquiales. No se observa linfonodos mediastínicos aumentados de tamaño. Derrame pleural laminar bilateral. Traquea y bronquios ppales permeables, bronquiectasias en segmento medial del LM. Engrosamiento de paredes bronquiales, focos de bronquiolitis y relleno alveolar en ambos lóbulos inferiores, asociado a atelectasias subsegmentarias. Edema generalizado del tejido subcutaneo y mediastinico.

Impresión:
Sin evidencia de tromboembolismo. Signos de hipertensión pulmonar. Drenaje venoso anomalo parcial LSD. Edema generalizado. Pequeños focos de consolidación y bronquiolitis en ambas bases, mínimo derrame pleural. Ateromatosis aortocoronaria.